HALLAZGOS: Arteria pulmonar de calibre normal, se obtuvo regular contraste tras la administración de contraste, a nivel del tronco pulmonar se alcanzo una densidad de 250 UH. No se observan defectos de llene sugerentes de tromboembolismo pulmonar. Aorta permeable, de calibre normal. Corazón de forma y tamaño normal, con relación VD-VI menor de 1. Tráquea y bronquios principales permeables. No se observan adenopatías mediastínicas. No se observan focos de condensación ni masas pulmonares. No se observa derrame pleural ni neumotórax. En los cortes abdominales se observa neumoperitoneo y leve cantidad de líquido perihepático y periesplénico denso. Enfisema de la pared del hemiabdomen derecho.
IMPRESIÓN: Examen sin signos sugerente de TEP.